Hallazgos:
Árbol traqueo - bronquial principal permeable. No se observa focos de condensación. En la língula se observa una masa sólida heterogénea de 55 x 27 mm, que compromete las tributarias venosas de dicho lóbulo. No se observa derrame pleural. Corazón de tamaño normal. No observo derrame pericárdico. Grandes vasos mediastínicos de calibre y trayecto normales. Engrosamiento parietal concéntrico del tercio inferior del esófago que se extiende hasta el cardias, de aspecto neoplásico. Gran adenopatía subcarinal de 37 x 66 mm. Adenopatías paraesofágicas de hasta 23 mm. Adenopatía retrocrural derecha de 17 mm. Esqueleto torácico sin lesiones infiltrativas evidentes.

Impresión:
Engrosamiento parietal esófago-gástrico de aspecto neoplásico, asociado a adenopatías mediastínicas y masa pulmonar izquierda.